Antecedentes puntos EPOC, sospecha de neumonía, se compara con tomografía de julio de 2019. Hallazgos. Vía aérea principal permeable, secreciones en el lumen de la tráquea. Enfisema pulmonar paraseptal leve y centrolobulillar confluente, que impresiona de mayor extensión del examen previo. Cambios fibróticos pulmonares bilaterales caracterizados por retículo y vidrio esmerilado asociado a bronquiectasias y bronquiolectasias por tracción, tanto peribroncovasculares como periféricas, de predominio basal y en el lóbulo superior derecho, que también han aumentado significativamente, con aumento de las áreas de panalización subpleurales bilaterales. Focos de condensación peribroncovasculares que comprometen los segmentos anteriores de los lóbulos superiores, el segmento lateral del lóbulo medio, el segmento superior del lóbulo inferior derecho y los segmentos basales posterior y lateral de ambos lóbulos inferiores. Grandes vasos mediastínicos de calibre conservado. Calcificaciones parietales aórticas y en troncos supraaórticos. Corazón de tamaño normal, no se observa derrame pericárdico. Calcificaciones coronarias. Marcapasos en región pectoral izquierda con extremo de electrodos en aurícula derecha y tercio apical del VD. Linfonodos prevasculares derechos, paratraqueales inferiores bilaterales y subcarinales de hasta 14 mm. Sin lesiones óseas de carácter agresivo.
Impresión: Hallazgos compatibles con neumonía multifocal, con patrón atípico para Covid 19. Progresión significativa del enfisema y de la fibrosis pulmonar. Derrame pleural laminar bilateral. Adenopatías mediastínicas. Ateromatosis aortocoronaria. Hallazgos compatibles con enfermedad pleural relacionada a asbesto.